TOMOGRAFÍA COMPUTADA DE TÓRAX
HALLAZGOS: Examen técnicamente adecuado, con buena opacificación de la arteria pulmonar y sus ramas. Trombos de aspecto agudo en ramas arteriales subsegmentarias para los segmentos medial y lateral del LM, inferior lingular, basal anteromedial y basal lateral del LII. Tronco de la arteria pulmonar de 24 mm de diámetro. Cámaras cardiacas de tamaño conservado, con relación VD/VI < 1. Grandes vasos mediastínicos sin alteraciones. Hipoplasia de la arteria vertebral derecha como variante anatómica. Adenopatías con focos cálcicos retrocrurales de 10 mm, paracardíaca de 14 mm y retroperitoneales de hasta 18 mm de diámetro menor. Engrosamiento pleural de aspecto neoplásico derecho, de hasta 20 mm de grosor, que erosiona y fragmenta el aspecto lateral de los arcos costales de la novena y décima costillas, que presentan extensa reacción perióstica de tipo agresivo, esta última con fractura en hueso patológico y con similares hallazgos en el aspecto anterior de la quinta y sexta costillas. Estos hallazgos se asocian a a moderado derrame pleural con algunas áreas de loculación en su aspecto más medial y atelectasia a pasiva del pulmón adyacente. Leve derrame pericárdico Árbol traqueo-bronquial principal permeable. Se observan múltiples nódulos sólidos en ambos campos pulmonares el de mayor tamaño a la derecha, mide 9 mm en segmento apical del LSD y a izquierda de 8 mm en el segmento apicoposterior del LSI. Patrón en vidrio esmerilado peribroncovascular periférico, principalmente en el campo pulmonar derecho. Columna torácica sin lesiones traumáticas ni infiltrativas evidentes. Enfisema de las partes blandas del hemitórax inferior y axila derechas. Parénquima tiroideo disminuido de tamaño. Reservorio de quimioterapia en la región pectoral izquierda y catéter venoso con extremo distal en vena cava superior. Numerosas lesiones hipodensas hepáticas, la de mayor tamaño mide aproximadamente en 77 x 42 mm en el segmento VII. Ascitis moderada - severa asociado a a engrosamiento de aspecto nodular del omento mayor y algunos focos cálcicos en la superficie del parénquima hepático superior.
IMPRESIÓN: Tromboembolismo pulmonar agudo subsegmentario, sin signos de sobrecarga del VD. Extenso derrame pleural parcialmente loculado, asociado a engrosamiento de la pleura parietal de aspecto neoplásico que erosiona arcos costales 5ª, 6ª, 9º y 10º, esta última con fractura de hueso patológico, según lo descrito. Numerosos nódulos sólidos en ambos pulmones de aspecto metastásico. Adenopatías retrocrurales, paracardíaca y retroperitoneales. Leve derrame pericárdico. Numerosas lesiones hipodensas hepáticas de aspecto metastásico. Signos tomográficos de carcinomatosis peritoneal. Enfisema de las partes blandas del hemitórax y axila derechos, de etiología no precisada por este método.